Hallazgos: Aorta torácica elongada, con leve dilatación de la raíz aorta y aorta ascendente proximal. Placas de ateroma en dominante mente hipodensas en la aorta descendente. Medidas de la aorta: Segmento Medida (mm) Anillo valvular aórtico 33 x 28 Porción sinusal 54 Unión sino-tubular 43 Aorta ascendente proximal 43 Aorta ascendente distal 42 Arco aórtico transverso 39 Arco aórtico distal 35 Istmo 34 Aorta descendente 29 Tronco de la arteria pulmonar de 26 mm de diámetro. Dilatación del VD mide 65 mm. Cavidades izquierdas de tamaño normal. Linfonodos mediastínicos de tamaño normal. Superficies pleurales y pericardio sin alteraciones. Árbol traqueo-bronquial principal permeable. No se observa imágenes de condensación ni nódulos sospechosos. Escaso tejido mamario retroareolar derecho de 16 mm. En el lóbulo tiroideo derecho se observan dos pequeños nódulos hipodensos de 4 mm. Esqueleto torácico sin lesiones traumáticas ni infiltrativas. Espondilosis dorsal.
Impresión: Dilatación de la raíz aórtica y aorta ascendente proximal. Ateromatosis aórtica. Dilatación del ventrículo derecho. Pequeños nódulos tiroideos derechos.